Hallazgos:
Árbol traqueo-bronquial principal permeable. Parénquima pulmonar sin imágenes de condensación ni nódulos sospechosos. Superficie pleural y pericardio sin alteraciones. Corazón de tamaño normal. Grandes vasos mediastínicos de trayecto y calibre conservado. Linfonodos mediastínicos de tamaño conservado. No se identifica lesiones óseas traumáticas ni destructivas. Como variante anatómica se observa ausencia de la 12° costilla izquierda y proceso transverso derecho de T12 prominente.

Impresión diagnóstica:
Estudio sin evidencia de diseminación torácica de primario conocido.